TC de tórax
Hallazgos: Arbol traqueobronquial principal permeable. Dilatación del tronco de la arteria pulmonar hasta 34 mm. Resto de vasos mediastínicos de calibre y trayecto normal Se identifican opacidades en vidrio esmerilado, densidades reticulares e intralobulillares, bronquiolectasias por tracción y panalización subpleurales, bilaterales asimétricas, con un leve predominio basal, discretamente aumentadas en la base izquierda. Opacidad focal en vidrio esmerilado en el segmento basal posterior del LII descrita previamente, no visualizable. Escaso enfisema pulmonar centrilobulillar sin cambios. Adenopatías mediastínicas subcarinales e hiliares bilaterales de hasta 14 mm Corazón levemente aumentado de tamaño, con una relación VD/VI mayor a uno. Esqueleto torácico sin lesiones destructivas. Pequeño cuerpo extraño pectoral izquierdo.
Impresión: Enfermedad pulmonar intersticial difusa con elementos de fibrosis, discretamente aumentada. Signos de hipertensión pulmonar. Escaso enfisema pulmonar.